TC de tórax

Hallazgos:
Vía aérea principal permeable, con secreciones bilaterales en bronquios subsegmentarios. Enfisema paraseptal leve y centroacinar confluente. Engrosamiento septal bilateral difuso, de predominio apical. Opacidades en vidrio esmerilado y pequeños focos de condensación en todos los lóbulos pulmonares, de distribución predominantemente periférica y mayor compromiso de los lóbulos superior e inferior derechos. Atelectasia parcial de los lóbulos inferiores. Nódulo sólido de 5 mm en segmento apical del lóbulo superior derecho (imagen 90), de similar tamaño. Leve derrame pleural bilateral no loculado, algo mayor a izquierda. Corazón de tamaño normal. Ateromatosis coronaria. No se observa derrame pericárdico. Arteria pulmonar, aorta y vasos arteriales supraaórticos permeables y de calibre normal. Ateromatosis aórtica y de vasos supraaórticos. Defecto de llene de 90 mm de longitud que se extiende desde el aspecto distal de la vena yugular interna derecha hasta la región proximal del la vena cava superior, con oclusión de hasta 70% del lumen, asociado a gas. Venas subclavias y yugular interna izquierda permeables. Adenopatías retrotraqueal de 8 mm, hiliares derechas de 10 mm y paracardíaca ipsilateral de 7 mm. No se observan lesiones óseas de aspecto agresivo. Fracturas antiguas costales bilaterales, de mayor número a izquierda, y del cuerpo y manubrio esternales. Puente costal en el aspecto anterior de la cuarta y quinta costillas izquierdas, como variante anatómica. Tiroides levemente aumentada de tamaño con nódulo a derecha de 8 mm. Catéteres yugular interno derecho y subclavio ipsilateral, ambos con sus extremos distales en vena cava superior. Reservorio de quimioterapia en tejido celular subcutáneo del hombro derecho, superficial al pectoral mayor, ingresa vía yugular interna derecha determinando pequeña dilatación focal, con extremo distal de su catéter en vena cava superior. Sonda enteral con extremo distal en yeyuno proximal. Edema del tejido celular subcutáneo de la pared torácica.

Impresión:
Opacidades en vidrio esmerilado multifocales que pueden corresponder a neumonía covid19. Trombosis aguda parcial de las venas yugular interna derecha, braquiocefálica y cava superior, asociada a gas, lo que podría reflejar infección. Extenso enfisema pulmonar. Leve derrame pleural bilateral no loculado. Ateromatosis aortocoronaria y de vasos supraaórticos.